TOMOGRAFÍA COMPUTADA DE TÓRAX

DESCRIPCIÓN DE HALLAZGOS:
Árbol tráqueo bronquial principal permeables. Atelectasias en banda en los segmentos medial del lóbulo medio y lingular inferior. Atelectasia parcial del lóbulo inferior izquierdo. Han disminuido las opacidades en vidrio esmerilado bilaterales peribroncovasculares del lóbulo inferior derecho y lóbulo medio. No se observa imágenes de condensación ni nódulos sospechosos. Ha aumentado el derrame pleural izquierdo, actualmente moderado. Corazón de tamaño normal. Pericardio fino. Leve cantidad de líquido pericárdico. Tronco de la arteria pulmonar mide 33 mm. El resto de los vasos mediastínicos de trayecto y calibre conservados. No se observa linfonodos mediastínicos aumentados de tamaño. No se observa lesiones óseas infiltrativas. Secuela de fracturas en los arcos costales anteriores segundo, tercero y cuarto derechos. Reservorio de catéter sobre el músculo pectoral mayor con catéter con extremo distal insinuado en aurícula derecha. Sonda enteral con extremo distal a nivel infradiafragmático. Aumento de densidad del tejido adiposo subcutáneo de la pared toracoabdominal compatible con edema.

IMPRESIÓN:
Moderado derrame pleural izquierdo. Atelectasia parcial del lóbulo inferior izquierdo. Disminución de las opacidades en vidrio esmerilado pulmonares derechas. Dilatación del tronco arterial pulmonar.